Hallazgos:
Árbol traqueobronquial principal permeable. Persiste el leve engrosamiento de las paredes bronquiales. Pulmones sin imágenes de condensación. El nódulo de 5 mm del LII ya no se visualiza. Ha aparecido un nódulo en vidrio esmerilado de 5 mm en el segmento inferior de la língula (Imagen 238). Banda atelectásica basal derecha. No se aprecia derrame pleural. Corazón de tamaño normal. Pericardio sin alteraciones Grandes vasos mediastínicos de trayecto y calibre normales. Linfonodos mediastínicos de tamaño normal Ganglio axilar derecho levemente aumentado de tamaño, sin variaciones. No se aprecia lesiones óseas traumáticas ni destructivas.

Impresión diagnóstica:
Sin hallazgos sospechosos de diseminación en el tórax. Se ha resuelto el nódulo del lóbulo inferior izquierdo. Nódulo lingular sin variaciones.